Descripción de hallazgos: Adecuada opacificación del tronco de la arteria pulmonar, sus ramas principales, lobares y segmentarias, sin identificarse defectos de llenado sugerentes de troboembolismo pulmonar. Tronco de la arteria pulmonar de calibre dentro de límites normales. Corazón de tamaño normal, con adecuada relación entre las cámaras. Árbol tráqueo-bronquial principal permeable. Parénquima pulmonar sin alteraciones. No se evidencia derrame pleural ni neumotorax.
Impresión: Examen sin signos sugerentes de tromboembolismo pulmonar